TC DE TÓRAX

HALLAZGOS:
Árbol tráqueo-bronquial principal permeable. Atelectasia subsegmentaria basal posterior derecha. Focos de relleno alveolar con patrón lineal adyacente a la aurícula derecha en el lóbulo medio asociado a opacidades en vidrio esmerilado en su periférica, compatible con una laceración pulmonar. No se observa otros focos de condensación ni nódulos mayores a 6 mm. Tubo de drenaje pleural ingresando por vía intercostal entre el quinto y sexto arco costal anterior, con extremo distal en el segmento posterior del lóbulo superior derecho. Derrame pleural marginal bilateral. Neumotórax marginal derecho. Corazón de tamaño normal. Pericardio fino. Grandes vasos mediastínicos de trayecto y calibre conservados. Pequeña burbuja aérea aislada en el mediastino. No se observan colecciones ni signos de sangrado reciente o activo. No se observan linfonodos mediastínicos aumentados de tamaño. No se observa lesiones óseas traumáticas ni infiltrativas. Fractura del quinto cartílago costal derecho y aumento de partes blandas adyacentes. Leve enfisema de partes blandas en la pared torácica antero-superior derecho.

IMPRESIÓN DIAGNÓSTICA:
Laceración pulmonar derecha. Neumotórax marginal apical derecho. Derrame pleural marginal bilateral. Fractura del quinto cartílago costal derecho. Leve enfisema de partes blandas.